HALLAZGOS:
Examen técnicamente limitado por poca insuflación pulmonar y artefactos por movimiento respiratorio. En estas condiciones: Vía aérea principal permeable, con aumento del diámetro anteroposterior de la tráquea. Enfisema centroacinar moderado y paraseptal leve. Retículo subpleural, bronquiectasias y bronquiolectasias por tracción basales derechos y, en menor medida, en la base pulmonar izquierda y región anterior de la língula y lóbulo medio. Engrosamiento septal bilateral, de predominio basal. Opacidades pleuroparenquimatosas apicales bilaterales, en língula y lóbulo medio. Quiste de 14 mm en segmento basal posterior del LID. Focos de vidrio esmerilado basales bilaterales en los aspectos posteriores de los campos pulmonares, posiblemente secundarios a hipoinsuflación. Nódulo sólido de 4 mm en segmento superior del LID (imagen 121). Nódulo sólido de 7 mm en el segmento basal anteromedial del LII (imagen 230). Pequeños nódulos calcificados en el LSD, benignos. Leve derrame pleural derecho, con el mayor lóculo intracisural de 90 mm de diámetro mayor, y leve a moderado a izquierda, donde destaca lóculo paravertebral de 150 mm de extensión en su eje mayor. Cardiomegalia. Extensa calcificación de vasos coronarios. Moderado derrame pericárdico. Aneurisma fusiforme de la aorta descendente en sus porciones torácica y abdominal (infrarrenal) de 32 mm y 28 mm en sus ejes anteroposteriores, respectivamente. Dilatación aneurismática de la aorta ascendente y arco aórtico. Leve dilatación del tronco de la arteria pulmonar, mide 30 mm. Ateromatosis aórtica y de vasos supraaórticos. Calcificaciones de la válvula aòrtica. Adenopatías paratraqueales inferiores bilaterales de hasta 11 mm a izquierda. No se observa lesiones óseas destructivas. Discreto acuñamiento anterior del cuerpo vertebral T9.

IMPRESIÓN DIAGNÓSTICA:
Examen técnicamente limitado. Enfisema pulmonar moderado. Signos de enfermedad pulmonar intersticial fibrosante, asimétrica, con predominio basal derecho, se sugiere controlar. Nódulo sólido de 7 mm en el LII, indeterminado. Leve a moderado derrame pleural bilateral con signos de loculación, según lo descrito. Cardiomegalia. Leve a moderado derrame pericárdico. Ateromatosis aortocoronaria y de vasos supraaórticos. Aneurisma fusiforme de aorta descendente en sus porciones torácica y abdominal infrarrenal. Leve dilatación del tronco de la arteria pulmonar. Adenopatías mediastínicas.